Tomografía computada de tórax
Antecedentes: VIH la reciente diagnóstico. Infección respiratoria.
Hallazgos: Tráquea y bronquios permeables, de calibre normal. Parénquima pulmonar sin focos de condensación ni nódulos sospechosos. No se observa derrame pleural. Aorta torácica y tronco de la arteria pulmonar de calibre conservado. Corazón de tamaño normal. No se observan linfonodos mediastínicos o hiliares mayores de 10 mm. No se observan adenopatías cervicales y/o axilares, solo algunos linfonodos prominentes. Estructura ósea sin lesiones.
Impresión diagnóstica: Examen sin hallazgos significativos.